INFORME DE TC DE TÓRAX

DESCRIPCIÓN DE HALLAZGOS:
Árbol tráqueo-bronquial principal permeable. Canula de traqueostomía en posición normal. Grandes vasos mediastínicos de trayecto y calibre normal.Calcificaciones parietales aorticas. Lineas venosas en vena cava superior. Han disminuido de tamaño los focos de condensación de los lóbulos inferiores, del lóbulo superior izquierdo y el derrame pleural bilateral. No se observa linfonodos mediastínicos aumentados de tamaño. Corazón de tamaño normal.